TC DE TÓRAX

HALLAZGOS:
Árbol traqueo-bronquial principal permeable. No se observa imágenes de condensación ni nódulos sospechosos. Nódulo subsólido de 4 mm en el segmento apical del lóbulo superior derecho (imagen 22). Fino retículo subpleural en los segmentos posteriores de ambos lóbulos inferiores, de predominio a derecha. Trazas de enfisema centroacinar y leve enfisema paraseptal. Superficies pleurales y pericardio sin alteraciones. Corazón de tamaño normal. Placas de ateroma cálcicas en las arterias coronarias. Gruesas calcificaciones en el plano valvular aórtico, con índice de calcio de 6748 UA. Dilatación aneurismática desde la región sinusal de la raíz aórtica y hasta la aorta ascendente, que mide hasta 48 mm, sin identificar placas de ateroma cálcicas significativas. Aorta ascendente ubicada a 26 mm del plano esternal a la altura del tronco pulmonar. La distancia mínima entre el pericardio y la tabla interna del esternón es de 5 mm a nivel de la apófisis xifoides. Tronco de la arteria pulmonar mide 26 mm. lacas de ateroma calcificadas marginales en el arco aórtico, aorta descendente y origen de los troncos supraaórticos. No se observan linfonodos mediastínicos, hiliares ni axilares aumentados de tamaño. Esqueleto torácico sin lesiones traumáticas ni infiltrativas. Espondilosis dorsal.

IMPRESIÓN DIAGNÓSTICA:
Dilatación aneurismática de la raíz aórtica y de la aorta ascendente. Valvulopatía aórtica cálcica. Ateromatosis aortocoronaria. Leve enfisema pulmonar. Fino retículo subpleural bibasal, inespecífico.